TC de tórax

Descripción de hallazgos:
Tráquea y bronquios principales permeables. Dilatación bronquial focal del segmento posterior del LSD, con contenido calcificado y que se acompaña de bandas atelectásicas. También se identifican algunas bronquiectasias en lóbulo medio que también presenta algunas calcificaciones endoluminales. Pulmones sin focos de condensación. En el segmento basal posterior del LII se identifica una opacidad mal definida de base pleural de 7 mm (imagen 203). Nódulos sólidos de 3 mm en el segmento apical del LSD (Imagen 37) y en el segmento lateral del LM (Imagen 156). No se observan otros nódulos mayores de 5 mm. En el segmento basal medial del LID se identifica una lesión quística de 13 mm, marginada parcialmente por vidrio esmerilado que pudiera estar en continuidad con la vía aérea. ¿Bronquiectasias quísticas?. Nódulos calcificados bilaterales, benignos. Leve enfisema centrolobulillar y paraseptal. Superficie pleural y pericárdica sin alteraciones. Corazón de tamaño normal. Grandes vasos mediastínicos de calibre y trayecto normales. Placas de ateroma calcificados en aorta y origen de la arteria subclavia izquierda. Linfonodo paracardíaco de 4 mm y paraaórtico de 8 mm . No se identifican linfonodos mediastínicos ni hiliares mayores de 10 mm. Linfonodo paratraqueal derecho parcialmente calcificado. Cambios degenerativos en columna dorsal. Nódulo tiroideo hipodenso en el lóbulo tiroideo izquierdo, mide 18 mm.

Impresión:
Nódulos pulmonares sólidos y pequeño opacidad nodular subpleural basal izquierda, de naturaleza indeterminada. Pequeñas adenopatía para aórtica y paracardíaca derecha, indeterminadas. Leve enfisema pulmonar. Lesión quística basal derecha marginada por vidrio esmerilado, que se sugiere controlar. Bronquiectasias y bronquiolitos, posiblemente de origen secuelar. Ateromatosis aórtica y de vasos supraaórticos. Nódulo tiroideo izquierdo.